TC de tórax

Antecedentes:
Síndrome febril sin foco, dolor abdominal, sospecha de neumonía Covid.

Descripción de hallazgos:
Vía aérea principal permeable. Focos de vidrio esmerilado y algunas imágenes de condensación periféricas bilaterales en todos los lóbulos, asociado a bandas parenquimatosas, con predominio bibasal. No se observa derrame pleural. Grandes vasos mediastínicos permeables. Placas de ateroma parcialmente calcificadas parietales aórticas. Dilatación aorta ascendente, mide 43 mm. Corazón de tamaño conservado, no se observa derrame pericárdico. Calcificaciones en arterias coronarias. Adenopatía subcarinal de 17 mm y algunos linfonodos hiliares de hasta a 10 mm. Pequeña hernia hiatal por deslizamiento. Sin lesiones óseas de carácter agresivo.

Impresión diagnóstica:
Hallazgos pulmonares altamente sugerentes de neumonía por Covid 19. Leve dilatación de aorta ascendente. Ateromatosis aortocoronaria. Hernia hiatal. Adenopatía subcarinal.